INFORME DE TC DE TÓRAX

HALLAZGOS:
Árbol tráqueo-bronquial principal permeable. Divertículo traqueal de 6 mm posterolateral a derecha. Se observan opacidades parchadas en vidrio esmerilado hacia ambos lóbulos superiores e inferiores, algunas de ellas de distribución peribroncovascular. Las apicales a derecha, impresionan mejor definidas que en estudio previo. Se asocia a este hallazgo, nódulos centrolobulillares en el lóbulo superior derecho, ya presentes en estudio de 2014. Bandas atelectásicas bilaterales, de predominio en hacia ambos lóbulos inferiores. Leve engrosamiento del intersticio peribroncovascular. Superficies pleurales y pericardio sin alteraciones. Corazón de tamaño normal. Grandes vasos mediastínicos de trayecto y calibre normal. Tronco de la arteria pulmonar mide 24 mm. Aorta ascendente mide 25 mm. Linfonodos mediastínicos prominentes, ninguno mayor a 10 mm. en su eje menor., sin cambios respecto a estudio previo. Esqueleto torácico sin lesiones traumáticas ni infiltrativas evidentes. Incidentalmente se observa esteatosis hepática difusa.

IMPRESIÓN DIAGNÓSTICA:
Opacidades en vidrio esmerilado bilaterales, de mayor extensión en lóbulo superior derecho respecto a estudio previo, asociado a bandas atelectásicas, que pueden estar en contexto inflamatorio-infeccioso. Considerar germen atípico. Nódulos centrolobulillares apicales a derecha, que impresionan sin variación significativa respecto a estudio previo. Esteatosis hepática difusa, como hallazgo incidental.